TC de tórax
Descripción de hallazgos: Se logra adecuado contraste a nivel de arteria pulmonar y ramas segmentarias. No se observan defectos de llene sugerentes de trombos. Arteria pulmonar levemente dilatada, hasta 31 mm. Cámaras cardiacas de tamaño normal, sin desviación de septo y con relación VD/VI menor a 1. Árbol tráqueo-bronquial principal permeable. Grandes vasos mediastínicos de trayecto y calibre normal. Ateromatosis aortocoronaria. Calcificaciones de la válvula mitral. Engrosamiento bronquial difuso asociado a opacidades en vidrio esmerilado multifocales bilaterales, en ocasiones adoptando un patrón de atenuación en mosaico. No hay derrame pleural. No se observa linfonodos mediastínicos aumentados de tamaño. Lesión de aspecto quístico renal derecha de 45 mm. Divertículos de colon no complicados.
Impresión: Examen negativo para tromboembolismo pulmonar. Hallazgos sugerentes de compromiso inflamatorio y/o infeccioso difuso de la vía aérea pequeña. Leve dilatación del tronco pulmonar. Ateromatosis aortocoronaria. Lesión de aspecto quístico renal derecha. Divertículos de colon no complicados.